TOMOGRAFÍA COMPUTADA DE TÓRAX

HALLAZGOS:
Engrosamiento bronquial bilateral con ocupación parcial de tráquea y bronquios principales, con ocupación completa de bronquios hacia los segmentos basales mayor a izquierda, asociando impactación mucosa de la vía aérea pequeña. Pequeños focos de relleno alveolar en el segmento apical del lóbulo superior derecho, lóbulo medio, segmento basal posterior del lóbulo inferior derecho y língula. Nódulos centrolobulillares de distribución difusa, subpleurales, algunos con configuración de árbol en brote. No se observan nódulos pulmonares sospechosos. Atelectasia parcial del lóbulo inferior izquierdo. Derrame pleural bilateral, laminar a derecha y moderado a izquierda. Pericardio sin alteraciones. Corazón de tamaño normal. Grandes vasos mediastínicos de trayecto y calibre normales. Calcificaciones parietales aórticas, coronarias y en válvula aórtica. No se observan linfonodos mediastínicos aumentados de tamaño. Aplastamientos vertebrales dorsales T7-T8-T9-T10-T12 y lumbares L1 y L3.

IMPRESIÓN DIAGNÓSTICA:
Nódulos centrolobulillares bilaterales y compromiso difuso de la vía aérea compatible con bronquiolitis infecciosa. Pequeños focos de relleno alveolar bilateral. Atelectasia parcial del lóbulo inferior izquierdo con signos de obstrucción bronquial por secreciones. Derrame pleural bilateral mayor a izquierda. Ateromatosis aórtica-coronaria. Calcificación en válvula aórtica. Aplastamientos vertebrales dorsales y lumbares.